TC de tórax

Descripción de hallazgos:
Vía aérea principal permeable, de calibre normal. No se observa focos de condensación ni nódulos de carácter sospechoso. Tenues focos peribroncovasculares de vidrio esmerilado en el segmento basal lateral del lóbulo inferior derecho y superior del lóbulo inferior izquierdo. Superficies pleurales lisas, sin derrame. Grandes vasos mediastínicos y de calibre normal. Corazón de tamaño normal, escasa cantidad líquido pericárdico. No se observaron adenopatías, tampoco lesiones óseas de carácter agresivo.

Impresión diagnóstica:
Tenue vidrio esmerilado en lóbulos inferiores, posiblemente en contexto de neumonía viral en evolución.